Informe de TC de tórax
Hallazgos: Árbol traqueo-bronquial principal permeable. Persisten los pequeños nódulos bilaterales sólidos y en vidrio esmerilado de predominio periférico, asociados a tenues opacidades reticulares periféricas, de predominio derecho, que impresionan de leve mayor cuantía respecto a estudio previo. Atelectasia subsegmentaria basal derecha. No se observa focos de condensación. No se observa derrame pleural ni neumotórax. Corazón de tamaño normal. No se observa derrame pericárdico. Grandes vasos mediastínicos de trayecto y calibre conservados. No se observa linfonodos hiliares ni medistínicos aumentados de tamaño. Esqueleto torácico sin lesiones traumáticas. Foco de enostosis en cuerpo vertebral T9. Pequeña hernia hiatal por deslizamiento.
Impresión: Pequeños nódulos pulmonares bilaterales sin cambios. Tenues opacidades reticulares periféricas, sugerentes de enfermedad pulmonar intersticial inicial. Hernia hiatal.